Tomografía computada de tórax

Hallazgos:
Tubo traqueal con su extremo distal aproximadamente a 60 mm de la carina. Escasa secreciones en tráquea. No se observa focos de condensación. Leve derrame pleural bilateral, asociado a atelectasias parciales de los lóbulos inferiores. No se observa nódulos pulmonares de aspecto sospechoso. Corazón de tamaño normal. Pericardio sin alteraciones. Grandes vasos mediastínicos de trayecto y calibre conservados. Ateromatosis cálcica aórtica de vasos supraaórticos, aorta y arterias coronarias. Catéter venoso yugular derecho, con su extremo distal en vena cava superior. Adenopatía paracardiaca derecha de 6 mm. No se identifica otros linfonodos mediastínicos aumentados de tamaño No se observa lesiones óseas traumáticas ni destructivas en el esqueleto torácico. Sonda enteral con su extremo distal infradiafragmático. Edema de partes blandas en cara lateral de tórax, de forma bilateral.

Impresión:
Leve derrame pleural bilateral, con atelectasias pasivas parciales de lóbulos inferiores. Adenopatía paracardiaca derecha, inespecífica. Ateromatosis aórtica, de vasos supraaórticos y coronaria.